Hallazgos: Moderado hidroneumotórax izquierdo de similar extensión, con aumento del componente líquido y disminución proporcional del contenido aéreo como evolución esperable. Catéter multipropósito en receso costofrénico posterior izquierdo, sin cambios de posición. Persiste leve derrame pleural derecho y pericárdico de similar cuantía. Resto del estudio sin cambios significativos.